Tomografía computada de tórax

Hallazgos:
Vía aérea principal permeable, con engrosamiento difuso de paredes bronquiales. En este examen se evidencia progresión de la disminución del volumen pulmonar derecho, dado principalmente atelectasia cicatricial del lóbulo superior. Han aumentado las áreas de condensación derechas y han aumentado de tamaño de las cavitaciones en su espesor, especialmente en los segmentos posterior del lóbulo superior y superior del lóbulo inferior. Aumento de tamaño de los nódulos pulmonares bilaterales, uno del segmento basal lateral del lóbulo inferior derecho (de 10 a 12 mm, imagen 177), otro adyacente a vaso del segmento basal posterior del lóbulo inferior izquierdo (de 7 a 13 mm, imagen 181) y otro cavitado en el segmento basal posterior del lóbulo inferior derecho, actualmente mide 8 mm (imagen 175, previamente medía 5 mm). No han aparecido otros nódulos. Enfisema y cambios fibróticos subpleurales en el pulmón izquierdo, estables. Engrosamiento y líquido pleural a derecha, algo mayor. Superficie pericárdica sin alteraciones. No se identifica derrame pleural. Grandes vasos mediastínicos de calibre normal. Calcificaciones parietales en aorta, vasos supraaórticos y coronarias. Corazón de tamaño normal. Calcificación del anillo mitral. Estabilidad en tamaño de las adenopatías mediastínicas. No se observa lesiones óseas de aspecto agresivo.

Impresión:
Aumento de las condensaciones, algunas cavitadas, en el pulmón derecho. Aumento de tamaño de los nódulos pulmonares bilaterales. Resto examen sin cambios significativos.